Informe de TC de tórax
Descripción de hallazgos: Examen limitado por hipoinsuflación pulmonar y artefacto por movimiento en ambas bases pulmonares. Vía aérea central permeable. No se identifican focos de condensación ni nódulos pulmonares mayores de 3 mm. Tenues opacidades en vidrio esmerilado de la base pulmonar izquierda. Corazón de tamaño conservado, sin signos de derrame pericárdico. No se observa derrame pleural. Superficies pleurales regulares. Arteria pulmonar aumentada de calibre, mide 30 mm de diámetro. Resto de vasos mediastínicos principales de calibre conservado. No se observan linfonodos mediastínicos aumento de tamaño.
Impresión: Tenues opacidades en vidrio esmerilado de la base pulmonar izquierda, posiblemente secundarias a la hipoinsuflación, impresionando menos probable que correspondan a focos inflamatorios. Se sugiere controlar. Aumento del calibre de la arteria pulmonar.